TC DE TÓRAX
HALLAZGOS: Mastectomía derecha. Se logra adecuado contraste a nivel de arteria pulmonar y ramas segmentarias.No se observa defectos de llenado sugerentes de trombos. Arteria pulmonar a nivel de la bifurcación de calibre normal. Grandes vasos mediastínicos de trayecto y calibre normal. Cámaras cardiacas de tamaño normal, sin desviación de septo y con relación VD/VI menor a 1. Árbol tráqueo-bronquial principal permeable. Bronquiectasias y engrosamiento del intersticio axial con retracción severa del lóbulo superior derecho de aspecto cicatricial. Engrosamiento intersticial perilinfático bilateral de predominio basal posterior . No se observa derrame pleural. Adenopatías paraaórticas de hasta 14mm.
IMPRESIÓN: Examen negativo para tromboembolismo pulmonar actual. Cambios de aspecto cicatricial en lóbulo superior derecho. Engrosamiento intersticial perilinfático que podría corresponder a linfangitis carcinomatosa. Adenopatías mediastínicas.